TC DE TÓRAX
DESCRIPCIÓN DE HALLAZGOS: Árbol traqueo-bronquial principal permeable. Secreciones en tráquea distal y bronquio fuente izquierdo, que se desplazan tras la adquisición post-tos. No se observan imágenes de condensación ni nódulos sospechosos. Superficies pleurales y pericardio sin alteraciones. Corazón de tamaño normal. Grandes vasos mediastínicos de trayecto y calibre normales. El tronco de la arteria pulmonar mide 27 mm. Ateromatosis cálcica de aorta, troncos supraaorticos y coronarias. No se observan linfonodos mediastínicos aumentados de tamaño. Cambios degenerativos de columna dorsal.
IMPRESIÓN DIAGNÓSTICA: Examen sin evidencias de diseminación intratorácica. Ateromatosis aorto-coronaria.